Antecedentes clínicos: Estudio preoperatorio cirugía de revascularización miocárdica. Tabaquismo IPA20.
Descripción de hallazgos: Traqueobronquial principal permeables. Engrosamiento bronquial difuso bilateral y algunas secreciones traqueobronquiales. Trazas de enfisema pulmonar centroacinar No se identifican imágenes de condensación ni nódulos pulmonares sospechosos mayores de 4 mm. Blandas atelectásicas en ambos lóbulos inferiores. Superficies pleurales sin alteraciones. Pericardio fino, sin derrame ni adherencias a la pared anterior del tórax. Distancia amplia del borde posterior del esternón a la pared del VD. Corazón de tamaño normal. Extensas calcificaciones en vasos coronarios. Grandes vasos mediastínicos de calibre normal. No identifico calcificaciones parietales significativas en la aorta ascendente. Leves calcificaciones en aórtico. Troncos vasculares supraaórticos de origen convencional y calibre conservado, con leve calcificación en origen de ambas subclavias. No identifico adenopatías mediastínicas. Esqueleto torácico sin lesiones agresivas. Foco de enostosis en cuerpo vertebral dorsal alto.
Impresión: Ateromatosis aortocoronaria y de vasos supraaórticos, no identificando placas calcificadas en segmento ascendente. Trazas de enfisema pulmonar.